Informe de TC de tórax
Descripción de hallazgos: Árbol traqueobronquial principal permeables. No observo focos de condensación ni nódulos pulmonares sospechosos. Engrosamiento intersticial intralobulillar asociado a tenues opacidades en vidrio esmerilado de ubicación subpleural en ambos lóbulos inferiores, de predominio posterior. No se observa panal. El parénquima pulmonar comprometido corresponde a menos del 20% (estimación visual). Superficie pleural sin alteraciones. Corazón de tamaño normal. No observo derrame pericárdico. Grandes vasos mediastínicos de trayecto y calibre normales. No observo linfonodos mediastínicos aumentados de tamaño. Esqueleto torácico sin lesiones traumáticas ni infiltrativas evidentes. Dilatación del esófago distal.
Impresión: Los hallazgos descritos son compatibles con enfermedad intersticial asociada a enfermedad de base (posiblemente NSIP). Compromiso estimado menor al 20%.